Tomografía computada de tórax
Hallazgos: Árbol tráqueo-bronquial principal permeable. Grandes vasos mediastínicos de trayecto y calibre normal. Nódulo hipodenso de 2 cm de diámetro en el lobulo tiroideo derecho. Pulmones bien insuflados, sin sombras de condensación. Nódulo de 2mm en segmento lingular, de similares características a examen de Junio del 2011. No se observa derrame pleural. No se observa linfonodos mediastínicos aumentados de tamaño. Corazón de tamaño normal. Leve aumento de grosor del pericardio. Engrosamiento parietal concéntrico del esófago distal, sin cambios
Impresión diagnóstica: Nódulo pulmonar de naturaleza indeterminada, estable en tamaño. Nódulo tiroideo. Engrosamiento parietal esofágico sin variaciones.